Descripción de hallazgos: Examen técnicamente adecuado, con buena opacificación de la arteria pulmonar y sus ramas. Defecto de llene compatible con trombo en la rama para el segmento anterior del lóbulo superior izquierdo. Tronco de la arteria pulmonar de 26 mm de diámetro. Cámaras cardiacas de tamaño conservado, con relación VD/VI < 1. Grandes vasos mediastínicos sin alteraciones. Ateromatosis aortocoronaria. No se observan linfonodos mediastínicos aumentados de tamaño. Superficies pleurales y pericardio sin alteraciones. Árbol traqueo-bronquial principal permeable. Enfisema paraseptal sustancial bilateral y enfisema centrolobulillar moderado. En el segmento superior del lóbulo inferior izquierdo se identifica un nódulo espiculado, de 9 mm. Atelectasias subsegmentarias bilaterales. Esqueleto torácico sin lesiones.
Impresión diagnóstica: Tromboembolismo pulmonar en rama para segmento anterior de lóbulo superior izquierdo, sin signos de sobrecarga derecha. Enfisema pulmonar. Nódulo pulmonar en el lóbulo inferior izquierdo, no se pueden descartar origen neoplásico. Ateromatosis aortocoronaria.